Hallazgos: Vía aérea principal permeable. Tubo traqueal a 19 mm de la carina. Condensación casi completa de los lóbulos inferiores y del segmento posterior del lóbulo superior derecho. Además persisten los extensos focos de condensación parcheados asociados a vidrio esmerilado en los restantes segmentos pulmonares, observándose disminución del compromiso en vidrio esmerilado en el lóbulo superior izquierdo especialmente en la língula y, en menor medida, en el lóbulo medio. Persiste la lesión cavitada en segmento basal posterior del lóbulo inferior izquierdo de 18 mm. Otras imágenes quística más pequeñas en el lóbulo superior derecho, también sin cambios. Leve derrame pleural derecho. No se observa neumotórax. Dilatación de la arteria pulmonar hasta 31 mm. Corazón aumentado de tamaño. No se observa derrame pericárdico, tampoco adenopatías. Sonda enteral avanzada a estómago. Catéteres centrales yugular izquierdo y de inserción periférica derecho con extremos en vena cava superior. Cánulas de ECMO (2) con extremos en la unión cavo - atrial superior y en la vena cava inferior intratorácica. Sin lesiones óseas de carácter agresivo.